TC de tórax
Hallazgos: Aorta torácica de calibre y trayecto conservado. En los segmentos visualizados de la aorta torácica y abdominal, no se identifica aumento de densidad espontánea parietal sugerente de hematoma intramural, salientes de perfil compatibles con úlceras penetrantes ni signos de disección. Leve dilatación del tronco de la arteria pulmonar, que mide hasta 31 mm de diámetro. Corazón de tamaño normal. No se identifican adenopatías mediastínicas No se observa derrame pleural ni pericárdico. Árbol traqueo-bronquial principal permeable. No se identifican focos de condensación ni nódulos pulmonares aspecto sospechoso Algunas bandas atelectásicas subsegmentarias bibasales No se observan lesiones óseas torácicas destructivas.
Impresión diagnóstica: Examen sin evidencias de síndrome aórtico agudo. Leve dilatación del tronco arteria pulmonar, inespecífico.